TC DE TÓRAX
HALLAZGOS: Tráquea y bronquios permeables. Leve engrosamiento bronquial. Enfisema pulmonar centrolobulillar y paraseptal leve. Numerosos nódulos pulmonares bilaterales que han aumentado de tamaño comparar con estudio de febrero. El mayor de ellos a derecha en el lóbulo inferior de 9 mm (imagen 207) y a izquierda de hasta 7 mm (imagen 224). No han aparecido otros nódulos. Cambios cicatriciales apicales derechos sin cambios. Derrame pleural marginal bilateral. No se observan placas pleurales en este control. Aorta torácica y arteria pulmonar de calibre conservado. Placas de calcio en la pared aórtica y arterias coronarias. Vía venosa en vena cava superior. Corazón de tamaño normal. Leve cantidad de líquido pericárdico. No se observan adenopatías mediastínicas o evidentes adenopatías hiliares. Linfonodos cervicales inferiores y axilares normales. No se observan evidentes lesiones óseas destructivas o infiltrativas.
IMPRESIÓN DIAGNÓSTICA: Nódulos pulmonares bilaterales compatibles con metástasis, que no presentarían cambios significativos según informe previo. Derrame pleural marginal bilateral.